TC DE TÓRAX

DESCRIPCIÓN DE HALLAZGOS:
Árbol tráqueo bronquial principal permeable, con algunas secreciones que se movilizan. Atelectasias subsegmentarias bibasales. No se observan focos de condensación. Pequeñas bulas bilaterales, sin cambios. Han aparecido pequeños nódulos bilaterales, la mayoría de ellos de contornos mal definidos y morfología irregular, con algunas espículas, los de mayor tamaño se ubican en el lóbulo superior izquierdo de 7 mm (Imagen 96), y en lóbulo superior derecho (Imagen 257), de 6 mm. Algunos de estos nódulos tocan la superficie pleural sin deformarla. No se observa derrame pleural. Corazón de tamaño normal. Superficies pericárdicas sin alteraciones. Grandes vasos mediastínicos de calibre y trayecto conservado. No se observan trombos en la circulación pulmonar. No se observan adenopatías mediastínicas o hiliares. Reservorio de quimioterapia de la pared torácica anterior derecha con su catéter intravascular, con extremo distal en vena cava superior. No se observa lesiones traumáticas ni destructivas evidentes.

IMPRESIÓN:
Nódulos y opacidades nodulares bilaterales, no visibles en estudio previo, que dada su morfología son sugerentes de corresponder a pequeños focos de origen inflamatorio. Eventualmente podría plantearse la posibilidad de implantes secundarios de presentación poco habitual. Atelectasias subsegmentarias.